TC de tórax

Hallazgos:
Adecuada opacificación de arteria pulmonar y sus ramas principales, identificando un defecto de llene que se extiende desde el extremo distal de la rama principal derecha hacia el ramo intermedio y rama para lóbulo medio y sus segmentos medial y lateral. Además se aprecian otros trombos en las ramas para el lóbulo superior derecho con extensión hacia sus ramas segmentarias, en el segmento basal posterior derecho y en el segmento apicoposterior del LSI. Corazón de tamaño conservado. Relación VD / VI menor de 1. Tronco de la arteria pulmonar de 29 mm. Pericardio y superficies pleurales sin derrame significativo. Árbol tráqueo-bronquial principal permeable. Tubo traqueal en buena ubicación. Similar distribución y extensión de las opacidades pulmonares bilaterales, observando incremento de su densidad determinando imágenes de condensación hacia la periferia de la língula y de ambos lóbulos inferiores, y hacia el aspecto posterior de ambos lóbulos superiores. Se asocia engrosamiento de los septos y leve disminución de volumen. Bronquiectasias hacia los lóbulos inferiores, algunas ya visibles en estudio previo. Leve enfisema centrilobulillar y paraseptal. Aorta torácica de calibre normal. Leve calcificación parietal del arco aórtico y en troncos supraaórticos. Calcificación en vasos coronarios izquierdos. Adenopatía subcarinal de 13 mm, sin cambios. Restantes linfonodos del mediastino menores de 10 mm. Resto sin cambios.

Impresión diagnóstica:
Tromboembolismo pulmonar agudo, con compromiso distal de la rama principal derecha, de ramas lobares ipsilaterales y segmentarias bilaterales. No se asocian signos tomográficos de sobrecarga ventricular derecha. Control de neumonía COVID-19, que muestra incremento en densidad de las opacidades pulmonares y estabilidad en su extensión. Se asocia diminución de volumen y dilatación bronquial hacia las bases.